Descripción de hallazgos: Vía aérea principal permeable. Pulmones adecuadamente insuflados. No se observan focos de condensación ni nódulos sospechosos. Opacidades nodulares pericisurales derechas de las hasta 5 mm, que pueden corresponder a linfonodos. Discreto engrosamiento septal hacia las bases pulmonares. Leve enfisema pulmonar centroacinar. Nódulo calcificado benigno en segmento apical de lóbulo superior derecho. Superficies pleurales y pericardio sin alteraciones. Grandes vasos mediastínicos de calibre conservado. Reservorio de quimioterapia en región pectoral izquierda con extremo distal en vena cava superior. Corazón de tamaño normal. No se observan linfonodos mediastínicos aumentados de tamaño. Pequeño linfonodo pericardiofrénico anterior de 5 mm. No se identifican lesiones óseas destructivas en el esqueleto torácico. Glándula tiroides aumentada de tamaño y de aspecto heterogéneo.
Impresión: Sin evidencia de diseminación en el tórax. Discreto engrosamiento septal basal bilateral, inespecífico. Eventualmente controlar considerando antecedente de quimioterapia. Leve enfisema pulmonar. Bocio.